Descripción de hallazgos: Tráquea y bronquios principales permeables. Marcada alteración difusa de la arquitectura pulmonar caracterizada por disminución de volumen, panalización, reticulo intra lobulillar y bronquiectasias por tracción, de distribución cortical y predominio basal. No observo foco de consolidación. No se demostró derrame pleural. Pericardio fino, sin derrame. Adenopatías mediastínicas paratraqueales y subcarinales de hasta 10 mm, no confluentes.
Impresión: Enfermedad pulmonar difusa fibrosa de patrón consistente con UIP. Adenopatías mediastínicas en este mismo contexto.